TC de tórax
Descripción de hallazgos: Tráquea y bronquios principales permeables. Cambios postquirúrgicos en el pulmón derecho. Densidades lineales de aspecto residual en lóbulo medio y língula. Nódulo sólido de 3 mm de diámetro en segmento superior del lóbulo inferior derecho, sin cambios. Nódulo mediastínico anterior de 15 mm sin cambios. Corazón de tamaño normal. Grandes vasos mediastínicos de trayecto y calibre normales.
Impresión diagnóstica: Cambios post-quirúrgicos en el pulmón derecho. Nódulo pulmonar y nódulo mediastínico sin cambios.